TC de tórax
Hallazgos: Árbol tráqueo bronquial principal permeable. Pulmones adecuadamente insuflados sin imágenes de condensación, ni compromiso intersticial. Nódulos pulmonares calcificados, probablemente granulomas. Atelectasia subsegmentaria de pequeño tamaño del lóbulo medio. Superficies pleurales y pericardio sin alteraciones. Corazón de tamaño normal. Grandes vasos mediastínicos de calibre y trayecto normales. Aorta abdominal con escasa calcificación parietal. No se observan linfonodos mediastínicos mayores a 10 mm. Esqueleto torácico sin lesiones traumáticas o destructivas evidentes.
Impresión: Sin hallazgos de significado patológico.